Descripción de hallazgos:
Tubo traqueal bien posicionado. Tráquea distal y bronquios principales permeables. Extenso patrón de relleno alveolar pulmonar, de predominio en lóbulos inferiores, con broncograma aéreo. Derrame pleural moderado a derecha, sin realce de las hojas pleurales. Corazón y vasos mediastino de calibre conservado, moderado derrame pericárdico. Moderada calcificación de la aorta torácica y arterias coronarias. El esófago presenta paredes engrosadas, parcialmente en su dos tercios distales, e imágenes de varices esofágicas.

Impresión:
Extenso patrón de relleno alveolar multifocal de predominio lóbulos inferiores sugerentes de neumonía multifocal extensa. Derrame pleural derecho de moderada cuantía. Ateromatosis aórtica y coronaria, con placas calcificadas. Varices esofágicas, engrosamiento de la pared del esófago inferior que puede reflejar cambios inflamatorios.